Informe de TC de tórax
Hallazgos: Traqueo y bronquio principales permeables. Nódulo alargado de aproximadamente 5 x 3 mm en el segmento basal lateral del lóbulo inferior derecho, que no ha cambiado respecto a examen previo. Ya no son visibles las opacidades centro-lobulillares del segmento posterior del lóbulo superior derecho. Estructuras vasculares mediastínicas permeables de calibre y trayecto normal. Corazón de tamaño normal. Tejido remanente tímico de características tomográficas normales. No hay adenopatías mediastínicas, axilares ni supraclaviculares.
Impresión diagnóstica: Sin evidencias de diseminación torácica de primario conocido, nódulo pulmonar del lóbulo inferior derecho estable. Resolución de las opacidades del lóbulo superior derecho, lo que indica naturaleza inflamatoria o infecciosa.